TC de tórax
Hallazgos: Árbol tráqueo-bronquial principal permeable. No se observa imágenes de condensación. Leve enfisema pulmonar centrolobulillar bilateral. Clip metálico y cambios postquirúrgicos en el lóbulo superior izquierdo con atelectasia en banda hacia distal, de similar tamaño. El nódulo en relación a la atelectasia previamente descrito no presenta variación significativa de tamaño midiendo 13 mm. Opacidad nodular en vidrio esmerilado de límites poco definidos en segmento posterior del lóbulo superior derecho, mide 8mm. No se observa derrame pleural. Grandes vasos mediastínicos de trayecto y calibre normales. Corazón de tamaño normal. No se observa linfonodos mediastínicos aumentados de tamaño. Linfonodo hiliar izquierdo de 10 mm sin variaciones. Reservorio en pared torácica anterior izquierda con catéter subclavio con extremo en vena axilar izquierdo. Fractura en arco lateral de la 5ª costilla izquierda.
Impresión diagnóstica: Control de neoplasia, con lesiones pulmonares estables. Fractura costal izquierda. Enfisema pulmonar leve.